HALLAZGOS: Vía aérea principal permeable. Bronquiectasia focal y banda parenquimatosa periférica en el segmento apical del lóbulo superior derecho, con impactaciones mucosas. No se observa focos de condensación. Nódulo pulmonar sólido en el segmento basal anteromedial del lóbulo inferior izquierdo de 5 mm (imagen 225). Finas imágenes lineales y reticulares periféricas pulmonares bilaterales, algo mayores en la base derecha, sin panalización ni bronquiolectasias por tracción. No se observa derrame pleural. Grandes vasos mediastínicos de calibre normal. Drenaje anómalo de vena pulmonar superior izquierda a vena innominada, de aproximadamente 7 mm a nivel de la desembocadura. Corazón de tamaño normal, calcificaciones en arterias coronarias y en relación a los músculos papilares izquierdos. No se observa derrame pericárdico. Pequeña hernia hiatal por deslizamiento. Estructuras tubulares periesofágicas distales, posiblemente várices. Cambios degenerativos en columna vertebral, con mínima disminución de altura anterior con vértebras dorsales medios. No se observa lesiones óseas de carácter destructivo.
IMPRESIÓN: Pequeño nódulo pulmonar basal izquierdo, de naturaleza indeterminada. Drenaje venoso pulmonar anómalo parcial izquierdo a vena innominada. Fino retículo subpleural bilateral, inespecífico. Ateromatosis coronaria. Hernia hiatal.